TC de tórax
Hallazgos: Examen con buena opacificación de la arteria pulmonar y sus ramas. No se observa defectos de llene de la arteria pulmonar compatible con trombos. Tronco de la arteria pulmonar mide 27 mm de diámetro. Cámaras cardiacas de tamaño conservado con relación VD/VI- menor a 1. Restantes vasos mediastínicos de trayecto y calibre conservados. Tortuosidad de la aorta descendente. Ateromatosis cálcica aórtica. Ateromatosis de arterias coronarias y de los vasos supraaórticos. Linfonodos mediastínicos de tamaño normal. Imagen lenticular hiperdensa que compromete la pleura y el parénquima de la periferia del lóbulo inferior derecho, aspecto secuelar. Árbol traqueo bronquial principal permeable. Tubo endotraqueal con extremo distal bien posicionado con extremo distal a 30 mm de la carina. Atelectasia parcial del segmento lateral del lóbulo medio y língula y subsegmentarias en los segmentos basales derechos. Leve derrame pleural a izquierda. Leve enfisema centrolobulillar y paraseptal con una bula apical derecha de 21 mm. Fusión parcial de la porción parcial de la séptima y octava costilla en los arcos costales posteriores.No se observa lesiones óseas traumáticas ni infiltrativas. Catéter central yugular derecho con extremo distal en vena cava superior. Material de estabilización en columna cervical inferior.
Impresión: Examen sin evidencias de tromboembolismo pulmonar. Leve derrame pleural izquierdo. Leve enfisema pulmonar.